TC de tórax

Descripción de hallazgos:
Destaca la presencia de una gran masa pulmonar que ocupa gran parte del lóbulo superior derecho, bien definida, con centro necrótico, que mide 100 x 109 x 116 mm en sus ejes transverso, anteroposterior y longitudinal respectivamente. Se eencuentra en íntimo contacto con la superficie pleural del ápice y del tercio superior de la pleura parietal posterior. Esta masa determina atelectasia pasiva de los segmentos apical y posterior del lóbulo superior derecho, persistiendo permeable sólo parte del segmento anterior. Hacia medial contacta el hilio pulmonar derecho, donde destaca la ausencia de visualización del bronquio del lóbulo superior derecho, el cual impresiona amputado por esta masa. Hiperinsuflación compensatoria de lóbulo medio. Leve enfisema paraseptal y centrolobulillar de distribución difusa. Distorsión arquitectural en ambas bases pulmonares, mayor a izquierda, de predominio subpleural, con fibrosis, retículo intralobulillar y bronquiectasias por tracción; no es clara la presencia de panalización. Imágenes quísticas de hasta 37 mm en el lóbulo inferior izquierdo. No se observa derrame pleural. Corazón de tamaño normal. No se observa derrame pericárdico. Grandes vasos mediastínicos de trayecto y calibre normales. Ateromatosis coronaria y de la aorta, con extensión a troncos supra aórticos, destacando una placa de ateroma hipodensa en el orígen de la arteria subclavia izquierda, que determina una estenosis del lumen vascular cercana al 60%. Adenopatías paratraqueales inferiores bilaterales, subcarinales y una subaortica, la mayor de 15 mm en su eje menor, localizada en la región subcarinal. Glándula tiroides de tamaño normal, con un nódulo hipodenso a derecha, de 11 mm. Esqueleto torácico sin lesiones traumáticas ni infiltrativas evidentes.

Impresión:
Gran masa pulmonar apical derecha, de aspecto neoplásico, que determina amputación del bronquio lobular superior y atelectasia pasiva de gran parte del lóbulo superior derecho, asociado a adenopatías mediastínicas bilaterales. Signos de enfermedad pulmonar intersticial difusa con fibrosis (Patrón de posible UIP). Leve enfisema pulmonar. Ateromatosis aorto-coronaria. Placa de ateroma hipodensa en el orígen de la arteria subclavia izquierda, que determina un 60% de estenosis del lumen vascular aproximadamente. Nódulo tiroideo derecho.